Tomografía computada de tórax

Hallazgos:
Examen técnicamente adecuado, con correcta visualización de contraste a nivel de arteria pulmonar y sus ramas. Imagen hipodensa lineal central en la rama para el lóbulo inferior izquierdo sugerente de trombo. Aumento de tamaño de la aurícula izquierda. La relación VD/VI es menor a 1. El tronco de la arteria pulmonar mide 36 mm. Resto de grandes vasos mediastínicos de calibre normal. Ramas supraaorticas de trayectos alongados. No se observan linfonodos mediastínicos mayores a 10 mm de diámetro menor. Vía principal traqueo-bronquial permeable, con secreciones en la tráquea. Atelectasias subsegmentarias bibasales. No se observa condensaciones ni nódulos sospechosos. Fractura antigua del 10mo arco costal posterior derecho. Acuñamiento del cuerpo vertebral T12. Nódulos sólidos suprarenales bilaterales, el mayor a izquierda de 23 mm.

Impresión diagnóstica:
Signos de tromboembolismo pulmonar lobar inferior derecho. Aumento de calibre del tronco de la arteria pulmonar.